TC de tórax
Hallazgos: Vía aérea principal permeable. Secreciones traqueales. Secreciones en la tráquea. Lesiones quísticas agrupadas en lóbulo medio, segmentos basales posteriores de ambos lóbulos y en la língula, algunas de ellas ramificadas, sin signos inflamatorios y que impresionan relacionadas con el árbol bronquial. Nódulo calcificado segmento superior del lóbulo inferior derecho No se observan nódulos sospechosos ni foco de condensación. Superficies pleurales y pericardio sin alteraciones. Grandes vasos mediastínicos de calibre conservado. Ateromatosis aórtica, del plano valvular aórtico y de troncos supraaórticos. Ulcera profunda en el cayado aórtico de 6 x 12 mm. Corazón de tamaño normal. Extensa ateromatosis coronaria. Cambios postquirúrgicos de revascularización miocárdica. No se observan linfonodos aumentados de tamaño. Fractura de la plataforma superior del cuerpo vertebral de T11. Acuñamiento anterior de cuerpos vertebrales dorsales bajos. Suturas de esternotomía continuas.
Impresión: Bronquiectasias bibasales. Ateromatosis aórtica y coronaria. Ulcera profunda en el cayado aórtico.